Informe de TC de tórax

Descripción de hallazgos:
Tráquea y bronquios principales permeables. Pulmones adecuadamente insuflados. No se observan focos de condensación. Finas atelectasias bibasales. Nódulos pulmonares bilaterales en su mayoría de similar tamaño y aspecto en relación a tomografía computada previa. Dos nódulos en el segmento basal posterior de LII han disminuido levemente su tamaño. Pleura y pericardio sin alteraciones. Corazón de tamaño normal. Grandes vasos mediastínicos de calibre y trayecto conservado. Linfonodos mediastínicos e hiliares menores a 10 mm en su eje menor. Esqueleto torácico sin lesiones infiltrativas ni traumáticas evidentes. Nódulos tiroideos hipodensos. Hernia de Bochdalek derecha con contenido adiposo. Hernia hiatal por deslizamiento. Catéter venoso central con reservorio subcutáneo en hemitórax derecho superior, con extremo distal insinuado en la aurícula derecha.

Impresión diagnóstica:
Nódulos pulmonares en su mayoría estables, salvo un par ubicados en el LII que han disminuido de tamaño. Nódulos tiroideos.